TC de tórax
Hallazgos: Árbol traqueo-bronquial principal permeable. Nódulo de 4 mm en segmento posterior del lóbulo superior derecho (imagen 145). Nódulo 5 mm en segmento lingular superior (imagen 164), sin cambios. Dos nódulos en vidrio esmerilado de 5 mm en segmento apical del lóbulo superior derecho ( imágenes 70 y 89), visible en estudio previo sin cambios. No se observa imágenes de condensación. Superficies pleurales y pericardio sin alteraciones. Corazón de tamaño normal. Grandes vasos mediastínicos de trayecto y calibre conservado. Placas de ateroma hipodensas aórticas y en el origen de los troncos supraaórticos. Adenopatía paratraqueal inferior derecha de 10 mm, sin cambios. Esqueleto torácico sin lesiones óseas traumáticas ni destructivas. Nódulo tiroideo izquierdo parcialmente calcificado, también sin cambios. Pequeña hernia hiatal por deslizamiento.
Impresión diagnóstica: Nódulos pulmonares bilaterales, de naturaleza indeterminada, sin cambios. Pequeña hernia hiatal. Resto del examen sin variaciones significativas.